TC de tórax
Hallazgos: Artefacto por movimiento que limita la evaluación de la imagen. Examen con correcta opacificación de la arteria pulmonar y sus ramas. No se identifican defectos de llenado en el árbol arterial pulmonar. El tronco de la arteria pulmonar mide 26 mm. Corazón aumentado de tamaño con dilatación ventricular y principalmente aurícular, con relación VD/VI < 1 Grandes vasos mediastínicos de trayecto y calibre conservados. Ateromatosis calcificada aórtica. No se observa linfonodos hiliares ni mediastínicas aumentados de tamaño. Foco de condensación basal en lóbulo inferior izquierdo. Derrame pleural bilateral moderado asociado a atelectasia pasiva parcial del lóbulo inferior derecho. El resto de la lesión pulmonar es limitada debido a la calidad de imagen. Vesícula en porcelana, con un cálculo de 20 mm en su lumen. Acentuada escoliosis y cambios degenerativos en esqueleto dorsolumbar. Lesión focal esclerótica de apófisis espinosa de T7, de naturaleza indeterminada.
Impresión: Examen sin evidencia de tromboembolismo pulmonar. Foco de condensación basal en el lóbulo inferior izquierdo. Derrame pleural bilateral moderado asociado a atelectasia pasiva basal derecha. Cardiomegalia. Ateromatosis calcificada aortoilíaca. Colelitiasis y vesícula en porcelana.